Tomografía computada de tórax

Descripción de hallazgos:
Árbol tráqueo-bronquial principal permeable. Engrosamiento difuso de las paredes bronquiales, con irregularidad de las paredes especialmente en lóbulo superior derecho y lóbulo medio. Leve disminución de las opacidades de relleno alveolar nodulares peribroncovasculares confluentes en el lóbulo medio y lóbulo superior derecho, en el pulmón izquierdo permanecen de similar cuantía. A las opacidades del lóbulo inferior derecho se ha agregado condensación y atelectasia parcial de los segmentos basales lateral y posterior, Ha aparecido leve derrame pleural bilateral, mayor a derecha. Leve derrame pericárdico sin cambios. Corazón de tamaño normal. Grandes vasos mediastínicos de trayecto y calibre habituales. Catéter venoso yugular derecho con extremo distal en vena cava superior. Algunos linfonodos hiliares y mediastínicos de hasta 11 mm, sin cambios significativos. Aumento de densidad del tejido adiposo mediastínico, sugerente de edema, presente en examen previo. También hay aumento de densidad del tejido adiposo subcutáneo de la pared toracoabdominal compatible con edema. Leve cantidad de líquido libre peritoneal perihepático. Bazo aumentado de tamaño, ha aparecido una imagen triangular de base periférica hipodensa en el parénquima, que puede corresponder a un infarto. Adenopatías retroperitoneales, presentes en examen previo. Esqueleto torácico sin lesiones infiltrativas.

Impresión diagnóstica:
Compromiso alveolar multifocal de aspecto inflamatorio - infeccioso, algo menor que en examen previo. Aparición de leve derrame pleural bilateral, mayor a derecha. Posible infarto esplénico. Resto del estudio sin cambios significativos.